TC de tórax

Hallazgos:
Vía aérea principal permeable. No se observan focos de condensación. Nódulos pulmonares bilaterales sólidos, de distintos tamaños, el mayor ubicado en la región basal del lóbulo inferior izquierdo, de contornos lobulados, mide aproximadamente 27 mm en su diámetro mayor. No presentan cambios con respecto a examen previo. No se observa derrame pleural ni neumotórax. Grandes vasos mediastínicos de calibre normal. Corazón de tamaño normal. Linfonodos mediastínicos de tamaño normal. Catéter venoso subclavio izquierdo con extremo en vena cava superior.

Impresión:
Nódulos pulmonares bilaterales, compatible con implantes secundarios, estables en tamaño